Tomografía computada de tórax
Descripción de hallazgos: Árbol traqueo-bronquial principal permeable. Focos de condensación parcheados con áreas de vidrio esmerilado en ambos campos pulmonares, que comprometen todos sus lóbulos, que han aumentado significativamente en densidad y extensión. El foco de condensación mejor definido se ubica en el segmento posterior del lóbulo superior derecho. Leve engrosamiento septal hacia lóbulos superiores. Leve derrame pleural bilateral, sin cambios significativos. Corazón de tamaño conservado. Moderado derrame pericárdico. Grandes vasos mediastínicos de trayecto y calibre normales. No se observa linfonodos mediastínicos aumentados de tamaño. Esqueleto torácico sin lesiones traumáticas ni infiltrativas evidentes. Catéter venoso yugular derecho y subclavio izquierdo, con extremo distal en vena cava superior. Moderada a severa cantidad de líquido libre peritoneal, de mayor cuantía en examen previo. Aumento de densidad del tejido adiposo subcutáneo de la pared toracoabdominal compatible con edema.
Impresión: Significativo aumento de compromiso alveolar bilateral. Leve derrame pleural bilateral. Moderado derrame pericárdico. Ascitis moderada, de mayor cuantía.